TC de tórax

Descripción de hallazgos:
Árbol tráqueo-bronquial principal permeable. Pulmones bien insuflados, sin imágenes de condensación. Nodulos pulmonares benignos calcificados de menos de 4 mm. Nódulo de 4 mm basal lateral del LII, sin variación respecto a TC previa. Nódulo poligonal subpleural de 6 mm en LM. No se observa derrame pleural ni neumotórax. No se observa linfonodos mediastínicos aumentados de tamaño. Grandes vasos mediastínicos de trayecto y calibre normal. Corazón de tamaño normal, sin derrame pericárdico.

Impresión:
Nódulos pulmonares (2) de aspecto indeterminado.